Informe de TC de tórax

Hallazgos:
Árbol tráqueo bronquial principal permeable. No se observan focos de condensación. Tenues opacidades en vidrio esmerilado, mal definidas, en língula, de distribución peribronquial. Pequeño foco de relleno alveolar peri bronquial basal derecho. No observo nódulos mayores a 4 mm. No se observa derrame pleural. Corazón de tamaño normal. Grandes vasos mediastínicos de trayecto y calibre conservado. Ateromatosis aórtica. Reservorio de quimioterapia en región pectoral derecha, cuyo extremo distal se encuentra insinuado en la aurícula derecha. No se observa lesiones óseas traumáticas ni destructivas en el esqueleto óseo torácico.

Impresión:
Foco de vidrio esmerilado en língula posiblemente inflamatorio - infeccioso. Ateromatosis aórtica.